Hallazgos:
Árbol traqueo-bronquial principal permeable. Pulmones sin imágenes de condensación ni nódulos de aspecto sospechoso. No se observa derrame pleural ni neumotórax. Corazón de tamaño normal. Pericardio sin alteraciones. Grandes vasos mediastínicos de trayecto y calibre normales. Escasas placas ateromatosas calcificadas aórticas. No se observan linfonodos mediastínicos aumentados de tamaño. Cambios degenerativos de la columna dorsal a nivel multisegmentarios.

Impresión:
Examen sin evidencias de diseminación torácica de primario conocido.